DESCRIPCIÓN DE HALLAZGOS: Tubo traqueal a 26 mm la carina. Árbol traqueo-bronquial principal permeable. Ocupación por contenido mucoso de algunos bronquios segmentarios de ambos lóbulos inferiores. Progresión de los extensos focos de condensación de ambos lóbulos inferiores, observando en control compromiso prácticamente lobar inferior bilateral. El foco de condensación del segmento posterior del lóbulo superior derecho también presenta aumento de tamaño. Se han agregado múltiples pequeñas opacidades nodulares y pequeños focos de relleno alveolar en língula, lóbulo medio y lóbulo superior izquierdo. Solo existe un pequeño foco de condensación en el segmento anterior del lóbulo superior derecho, que en control actual muestra menor densidad en vidrio esmerilado. No se observa derrame pleural ni pericárdico. Tronco de la arteria pulmonar de 26 mm de diámetro. Corazón de tamaño normal. Grandes vasos mediastínicos calibre y trayecto conservados. Algunos linfonodos paratraqueales inferiores bilaterales e hiliares bilaterales de hasta 10 mm. Numerosas adenopatías axilares bilaterales agrupadas de hasta 12 mm. Engrosamiento septal liso de predominio en ambos lóbulos inferiores. Esqueleto torácico sin lesiones.
IMPRESIÓN: Progresión de los extensos focos de condensación bilaterales de aspecto inflamatorio infeccioso, particularmente en ambos lóbulos inferiores, agregándose nuevos focos bilaterales según lo descrito. Adenopatías mediastínicas y axilares bilaterales. Resto estudio sin cambios significativos.